Informe de TC de tórax

Descripción de hallazgos:
Tráquea y bronquios principales permeables, estenosis relativa del bronquio del lóbulo inferior izquierdo, bronquios segmentarios de ambos lóbulos superiores y basales izquierdos, como manifestación de hileítis fibrosante. Engrosamiento de paredes bronquiales especialmente hacia lóbulos superiores. Pulmones disminuidos de volumen, opacidad retráctil de relleno alveolar y vidrio esmerilado que presentan similar extensión con respecto a estudio previo, si bien algunas han cambiado de localización. Aorta y arteria pulmonar de calibre normales. Calcificaciones aórticas y coronarias, moderada. Numerosos linfonodos hiliares y mediastínicos parcialmente calcificados. No observo alteración de la pleura, ni el pericardio. En la imagen de abdomen superior se ve un pequeño cálculo en el seno renal derecho.

Impresión diagnóstica:
Múltiples opacidades de relleno alveolar de predominio en lóbulos superiores que respecto al estudio previo presentan patrón migratorio, plantea neumonía eosinofila. Adenopatías hiliares y mediastínicas parcialmente calcificadas, con elementos de hileítis fibrosante, probablemente secuelar.